Tomografía computada de tórax

Hallazgos:
Árbol tráqueo-bronquial principal permeable. Grandes vasos mediastínicos de trayecto y calibre normal. Pulmones bien insuflados, sin imágenes de condensación. No se observa derrame pleural. No se observa linfonodos mediastínicos aumentados de tamaño. Corazón de tamaño normal. Numerosos nodulos pulmonares distribuidos al azar, de distintos tamaños, el mayor de 9 mm en el segnento anterior del lóbulo superior izquierdo. Lóbulo de la acigos (variante anatómica)

Impresión:
Nodulos pulmonares bilaterales, posiblemente metástasis de primario no conocido.